Informe de TC de tórax
Descripción de hallazgos: Árbol traqueo-bronquial principal permeable. No se observa foco de condensación. Nodulo solido de 4 mm en el lóbulo superior derecho (imagen 138) , sin cambios significativos respecto a estudio previo. Superficie pleural y pericardio sin alteraciones. Corazón de tamaño normal. Grandes vasos mediastínicos de calibre y trayecto normales. Dilatación de arterias bronquiales desde el arco aórtico y aorta descendente proximal, sin cambios. No se observa linfonodos mediastínicos aumentados de tamaño. No se observan lesiones óseas traumáticas ni destructivas en el esqueleto tóracico. Cambios degenerativos en la columna dorsal. Cambios post quirúrgicos de mastectomía izquierda.
Impresión diagnóstica: Nódulo pulmonar del lóbulo superior derecho, sin cambios significativos respecto a estudio previo. Leve dilatación de arterias bronquiales.